Tomografía computada de tórax
Hallazgos: Pulmones hipoinsuflados. Artefactos de movimiento. Árbol tráqueo-bronquial principal permeable. Grandes vasos mediastínicos de trayecto y calibre normal. Ateromatosis aórtica y calcificación en arterias coronarias. Parénquima pulmonar de aspecto conservado. Atelectasias bibasales. No se observa derrame pleural. No se observa linfonodos mediastínicos aumentados de tamaño. Corazón de tamaño normal.
Impresión: Atelectasias bibasales.